TC de tórax
Antecedentes: Cirugía bariátrica complicada, control de colecciones, sospecha neumonía, síndrome febril, colección gastroyeyuno anastomosis. Se compara con Angiotc del 5 de febrero de 2019.
Hallazgos: Vía aérea principal permeable. Atelectasia completa del lóbulo inferior izquierdo y parcial del lóbulo inferior derecho. Ha aparecido un foco de relleno alveolar periférico triangular de base pleural, con áreas centrales hipodensas y opacidades en vidrio esmerilado en el segmento anterior del lóbulo superior derecho. Pequeño nódulo calcificado en lóbulo superior derecho, benigno. Derrame pleural izquierdo leve a moderado, de similar cuantía. Grandes vasos mediastínicos permeables y de calibre normal. Pequeña imagen hipodensa en el lumen de rama subsegmentaria de la arteria pulmonar anterior del lóbulo superior derecho, que puede corresponder a trombo, en este estudio no angiográfico, no comparable con examen previo, por calidad estudio subóptimo de este último. Corazón de tamaño normal. No se observa derrame pericárdico. Catéter yugular derecho con extremo distal en vena cava superior. Linfonodos mediastínicos normales. Medio de contraste baritado en el esófago, de examen previo. No se observa lesiones óseas de aspecto agresivo.
Impresión diagnóstica: Foco de condensación y vidrio esmerilado del lóbulo superior derecho, que pudiera corresponder a pequeño infarto - hemorragia pulmonar secundario a tromboembolismo subsegmentario. Atelectasia lobar inferior izquierda y atelectasia parcial del lóbulo inferior derecho. Leve a moderado derrame pleural izquierdo, sin cambios.